TC DE TÓRAX
HALLAZGOS: Tráquea y bronquios principales derechos permeables. Engrosamiento difuso de las paredes bronquiales. Moderado enfisema pulmonar paraseptal y centrolobulillar. Masa infiltrativa central mal delimitada en el lóbulo inferior izquierdo, que determina amputación del bronquio lobar y atelectasia completa del mismo lóbulo, se extiende al hilio y se acompaña de grandes masas adenopáticas cervicales inferiores, mediastínicas paratraqueales superiores derechas e inferiores bilaterales, subcarinales, subaórticas, paraaórticas e hiliares bilaterales, con centro hipodenso, de aspecto necrótico, siendo la de mayor tamaño subcarinal de 45 x 42 mm. Las masas adenopáticas retrotraqueal y subcarinal contactan el esófago y no es posible determinar un plano de clivaje entre ambas estructuras. Derrame pleural izquierdo moderado, con contornos algo convexos en el lóbulo superior. No se observa neumotórax. No se observa nódulos pulmonares mayores de 4 mm. Arteria pulmonar y aorta permeables y de calibre conservado. Extensas placas de ateroma parcialmente calcificadas aórticas. Dudosos defectos de llene en ramas de la arteria pulmonar segmentarias del lóbulo medio y lóbulo inferior derecho, en este estudio no angiográfico. Corazón aumentado de tamaño forma global. No se observa derrame pericárdico. Calcificaciones coronarias. Lesión osteolítica con componente de partes blandas y esclerosis periférica en el tercio proximal del cuerpo del esternón, fracturada, con signos de consolidación en evolución. Hernia hiatal por deslizamiento. En el hígado se observa varias lesiones focales hipovasculares, la mayor de 12 mm en el segmento II. Quiste hepático lobulado de 74 mm adyacente al lecho vesicular. Nódulos de centro hipodenso en las glándulas suprarrenales, el mayor de 14 mm a derecha.
IMPRESIÓN DIAGNÓSTICA: Masa infiltrativa pulmonar del lóbulo inferior izquierdo de aspecto neoplásico, según lo descrito. Adenopatías hiliares y mediastínicas bilaterales. Moderado derrame pleural izquierdo con algunos signos de loculación. Lesión osteolítica fracturada en el cuerpo esternal, de aspecto secundario. Moderado enfisema pulmonar. Ateromatosis cálcica aortocoronaria. Cardiomegalia. Lesiones focales hepáticas y nódulos suprarrenales, que pueden corresponder a implantes secundarios. Posible tromboembolismo pulmonar segmentario derecho.